TC DE TÓRAX
HALLAZGOS: Adecuado contraste arteria pulmonar y ramas principales. No se observa defectos de llene sugerentes de trombos. Tronco de la arteria pulmonar de calibre normal, mide 23 mm. Corazón levemente aumentado de tamaño, con una relación VD-VI menor a 1. Leve cantidad de líquido pericárdico. Aorta torácica de calibre normal. No se observa linfonodos mediastinicos aumentados de tamaño. Vía aérea principal permeable. Canula de traqueostomía bien situada. Pequeñas áreas de relleno alveolar periféricas y fenómenos atelectásicos en los lóbulos inferiores. Engrosamiento del intersticio axial y periféricos asociados a algunas opacidades en vidrio esmerilado pulmonares bilaterales. Derrame pleural laminar derecho. No se observa neumotórax. Pequeña hernia hiatal por deslizamiento.
IMPRESIÓN DIAGNÓSTICA: Examen sin evidencias de tromboembolismo pulmonar. Cardiomegalia leve y derrame pericárdico laminar. Signos de edema intersticial pulmonar bilateral. Atelectasia y pequeñas áreas de relleno alveolar de los lóbulos inferiores. Derrame pleural laminar derecho. Linfonodos hiliares bilaterales levemente aumentados de tamaño.